Hallazgos:
Vía aérea central permeable. Incontables nódulos y masas pulmonares bilaterales de distribución al azar, algunos de ellos confluentes. No se observa derrame pleural ni neumotórax. Aorta permeable y de calibre conservado, con placas de ateroma parcialmente calcificadas parietales y en troncos supraaórticos. Arteria pulmonar de calibre normal. Corazón de tamaño normal. Calcificaciones en el plano valvular aórtico. No se observa derrame pericárdico. Linfonodos cervicales inferiores, mediastínicos e hiliares bilaterales aumentados de tamaño hasta 13 mm, algunos con centro hipodenso, especialmente en la región subcarinal. En el hilio izquierdo presentan calcificaciones puntiformes. Nódulo hipodenso tiroideo derecho de 7 mm.

Impresión:
Nódulos pulmonares bilaterales compatibles con implantes secundarios. Adenopatías cervicales inferiores, mediastínicas e hiliares bilaterales, algunas de centro hipodenso, lo que puede corresponder a necrosis. Ateromatosis cálcica aórtica y de troncos supraaórticos. Valvulopatía aórtica.